Tomografía computada de tórax

Hallazgos:
Se logra adecuado contraste a nivel de arteria pulmonar y ramas segmentarias. No se observan defectos de llene sugerentes de trombos. Arteria pulmonar a nivel de la bifurcación de calibre normal. Cámaras cardiacas de tamaño normal, sin desviación de septo y con relación VD/VI menor a 1. Árbol tráqueo-bronquial principal permeable. Grandes vasos mediastínicos de trayecto y calibre normal. Pulmones bien insuflados, sin imágenes de condensación. Múltiples nodulos pulmonares bilaterales presentes en estudio previo. No se observa derrame pleural ni neumotórax. No se observa linfonodos mediastínicos aumentados de tamaño. Corazón de tamaño normal. Reservorio de quimioterapia bajo músculo pectoral mayor izquierdo, con extremo distal ubicado en vena cava superior. Incidentalmente se observa a nivel de platillos inferiores de cuerpos vertebrales de T11 y T12 imágenes lineal de bordes escleróticos que pueden corresponder a focos de enostosis o implantes secundarios, se sugiere evaluar dirigidamente.

Impresión:
Examen negativo para tromboembolismo pulmonar. Nódulos pulmonares bilaterales presentes en estudio previo. Imágenes en cuerpos vertebrales de T 11 y T12 que se sugiere evaluar dirigidamente.